TOMOGRAFÍA COMPUTADA DE TÓRAX

DESCRIPCIÓN DE HALLAZGOS:
Tráquea y vía aérea principal permeable, de calibre normal. Pequeño traqueocele de 7 mm. Patron micronodular de disttribucion perilinfática en todos los lóbulos. En los segmentos basales del lóbulo inferior derecho, se observa una opacidad, con el aspecto de múltiples nódulos agrupadas, con nódulos satélite. No se observa derrame pleural o neumotórax. Corazón de tamaño normal. No se identifica derrame pericárdico. Numerosas adenopatías mediastínicas, hiliares y cervicales, bilaterales. Grandes vasos mediastínicos de trayecto y calibre normal, con placas ateromatosas calcificadas en el arco aórtico. Fina imagen hipodensa hepática, de aspecto quístico simple.

IMPRESIÓN:
Hallazgo compatible con Sarcoidosis.